HALLAZGOS: Tráquea y bronquios principales permeables. Parénquima pulmonar insuflado, presentando numerosos nódulos pulmonares que han aumentado de tamaño, por ejemplo: Nódulo del lóbulo inferior izquierdo mide 16 mm vs 13 mm en estudio previo (imagen 176). Nódulo del lóbulo medio mide 15 mm versus 14 mm en estudio previo (imagen 197). Nódulo del lóbulo superior derecho mide 13 mm versus 12 mm en estudio previo (imagen 123). No observo nuevos nódulos pulmonares. Alteración de la arquitectura pulmonar caracterizada por líneas e interfases irregulares, opacidades reticulares y bronquiolectasias por tracción de distribución preferente basal - Periférica, sin cambios significativos. Corazón y vasos del mediastino de calibre y trayecto normal, dilatación difusa del esófago torácico. Nódulo con densidad partes blandas del mediastino anterior, que mide 14 mm lo que representa estabilidad con respecto a estudio previo (imagen 109). No hay derrames pleural ni pericárdico. En cuanto a la estructura ósea del tórax se no se observa lesiones destructivas.
IMPRESIÓN: Neoplasia diseminada que muestra aumento de tamaño de implantes pulmonares. Nódulo mediastínico que permanece estable. Dilatación del esófago torácico, consistente con un trastorno motor.